Informe de TC de tórax
Hallazgos: Árbol tráqueo-bronquial principal permeable. Ateromatosis cálcica aortica. Aorta y tronco de la arteria pulmonar de calibre y trayecto conservados. Opacidad nodular retráctil en segmento apicoposterior de lóbulo superior izquierdo, de 6 mm, sin cambios. Pequeño nódulo de 3 mm en el segmento posterior del lóbulo superior derecho (imagen 71), también sin cambios. No se observa nódulos sospechosos. Atelectasia completa del lóbulo medio, ya presente en estudio previo, con bronquiectasias cilíndricas y algunas impactaciones mucosas. Bandas atelectásicas basales posteriores derechas. Atelectasia subsegmentaria en la língula. Imágenes aisladas enfisema centrolobulillar. No se observa derrame pleural. No se observa linfonodos mediastínicos aumentados de tamaño. Corazón de tamaño normal. No se observa derrame pericárdico. Pequeña hernia hiatal por deslizamiento. Secuelas de fracturas costales bilaterales. Fractura por aplastamiento del quinto cuerpo vertebral dorsal.
Impresión diagnóstica: Atelectasia del lóbulo medio. Ateromatosis cálcica aortica. Fractura vertebral dorsal por aplastamiento. Pequeña hernia hiatal.